TC de tórax

Descripción de hallazgos:
Se obtuvo adecuado contraste en el tronco y las ramas de la arteria pulmonar. Hay una dilatación del tronco de la arteria pulmonar que alcanza 3 cm, se demostró una adecuada permeabilidad, hasta el nivel subsegmentario. Parénquima pulmonar con atenuación inhomogenea, configurando patrón en mosaico, difuso. Condensación atelectásica del lóbulo inferior izquierdo. Derrame pleural bilateral, de moderada cuantía a izquierda y leve a derecha, presenta componente intra cisural a derecha. La aorta torácica se presenta marcadamente tortuosa, con extensas calcificaciones parietales. El corazón leve aumentado de tamaño, dilatación de cavidades derechas y reflujo abundante de medio de contraste hacia vena cava inferior y venas hepáticas. Gruesas calcificaciones del anillo mitral y calcificaciones de arterias coronarias. Árbol traqueo bronquial principal permeable. No observo derrame pericárdico.

Impresión:
Sin evidencias de tromboembolismo pulmonar. Signos de hipertensión pulmonar, y sobrecarga ventricular derecho asociado a reflujo tricúspideo. Derrame pleural izquierdo de moderado cuantía, derrame pleural derecho con componente intra cisural. Ateromatosis calcificada coronaria.